Hallazgos:
El árbol traqueobronquial principal se observa permeable. Grandes vasos mediastínicos de trayecto y calibre normal. No se observan linfonodos mediastínicos aumentados de tamaño. Insuflación pulmonar adecuada. No se observa nódulos pulmonares. Cámaras cardíacas de tamaño normal. Imagen nodular hipodensa de 4 mm de diámetro en el lóbulo tiroideo izquierdo, sin variaciones.